Informe de TC de tórax

Descripción de hallazgos:
Opacidad focal de distribución peribroncovascular, de aproximadamente 8 mm de diámetro en el segmento apical del lóbulo superior derecho. En este mismo segmento se observa una imagen nodular, con densidad en vidrio esmerilado, de aproximadamente 5 mm de diámetro. Nódulo de 3 mm de diámetro paracisural en el segmento superior del lóbulo inferior izquierdo. Árbol traqueo bronquial principal permeable. Estructuras vasculares mediastínicas sin alteraciones salvo algunas placas calcificadas en las paredes aórticas. Cámaras cardíacas de tamaño normal. Calcificaciones en arterias coronarias. Linfonodos subcarinales calcificados. No se observa derrame pleural.

Impresión:
Nódulos pulmonares de naturaleza indeterminada en el lóbulo superior derecho. Se sugiere controlarlos en plazo de tres a seis meses. Nódulo paracisural de aspecto benigno en el segmento superior del lóbulo inferior izquierdo. Ateromatosis cálcica aórtica y coronaria.